TC de tórax
Descripción de hallazgos: Arbol tráqueo bronquial principal permeable. No se observan focos de condensación. Se observa patrón reticular en ambas bases pulmonares, con formación de panal de abeja a nivel del receso costo-diafragmático posterior derecho, compatible con fibrosis. Tres pequeños nódulos pulmonares en el lóbulo superior derecho y uno en el lóbulo superior izquierdo y uno en el lóbulo inferior izquierdo menores a 3 mm. No se observan signos de derrame pleural ni neumotórax. Linfonodos mediastínicos de tamaño conservado. Corazón de tamaño en límite superior. Aorta y arteria pulmonar permeables, de calibre conservado. Calcificaciones parietales aórticas. Incidentalmente se observa pequeña hernia hiatal por deslizamiento. Algunos pequeños nódulos tiroídeos izquierdos, que debe ser estudiados dirigidamente con ecografía.
Impresión: Los hallazgos descritos a nivel parenquimatosos son compatibles con una enfermedad pulmonar intersticial leve con signos de fibrosis. El diagnóstico diferencial es de una UIP o NSIP inicial o una neumonía intersticial descamativa en el contexto de tabaquismo. Nódulos pulmonares bilaterales de aspecto indeterminado.